Tomografía computada de tórax

Hallazgos:
Tráquea y bronquios antes permeables. No se observa focos de condensación. Algunas densidades en vidrio esmerilado y nodulares centrolobulillares en la periferia del lóbulo inferior derecho. Imagen pulmonar alargada en relación a la cisura menor, que determina disminución de volumen del lóbulo superior derecho y del lóbulo medio, que se extiende hasta el hilio, asociada a leve disminución de calibre de los bronquios para dichos lóbulos. No se observa derrame pleural. Superficies pleurales lisas. Grandes vasos mediastínicos de calibre conservado. Extensas calcificaciones parietales aórticas y en troncos supraaórticos. Corazón de tamaño normal, con gruesas calcificaciones en el anillo mitral. No se observa derrame pericárdico. No se identifica adenopatías mediastínicas. Linfonodos hiliares derechos calcificados. Hernia hiatal paraesofágica, con ascenso del fondo y parte del cuerpo gástrico del tórax. Tiroides heterogénea, con nódulos hipodensos y calcificaciones a izquierda. Fracturas costales antiguas anteriores derechas. Pequeñas calcificaciones renales derechas. Nódulo exofítico renal derecho de 7 mm.

Impresión diagnóstica:
Opacidad pulmonar paracisural menor asociada a signos de disminución de volumen del parénquima adyacente, pudiera ser una lesión cicatricial. Se sugiere complementar con estudio contrastado. Signos inflamatorios de la vía aérea pequeña en el lóbulo inferior derecho. Hernia hiatal. Ateromatosis aórtica y de vasos supraaórticos. Nódulos tiroideos. Pequeño nódulo renal derecho.